Informe de TC de tórax

Hallazgos:
Árbol traqueo-bronquial principal permeable. Múltiples áreas de atenuación en vidrio esmerilado, de distribución periférica y peribroncovascular, bilaterales, difusas, algunas de ellas condensantes hacia las bases. Atelectasias subsegmentarias de ambos lóbulos inferiores. No se identifican nódulos sospechosos. Superficies pleurales y pericardio sin alteraciones. Corazón de tamaño normal. Grandes vasos mediastínicos de trayecto y calibre normales. Adenopatías paratraqueales derechas y subcarinales de hasta 12 mm. Esqueleto torácico sin lesiones de aspecto agresivo. En las porciones visibles del abdomen se identifica lesión de aspecto quística de hasta 62 mm en el riñón derecho.

Impresión:
Focos de vidrio esmerilado bilaterales sospechosos de neumonía por COVID-19. El diagnóstico diferencial incluye otras neumonías virales. Adenopatías mediastínicas, inespecífica.